Informe de TC de tórax
Hallazgos: Cáncer de la unión rectosigmoidea, etapificación. Se cuenta con imágenes previas de febrero de 1019. Hallazgos. Vía aérea principal permeable, con secreciones en el lumen de la tráquea. Enfisema paraseptal sustancial y centrolobulillar destructivo bilateral, asociado a opacidades en vidrio esmerilado periféricas de predominio basal, que se acompañan de bronquiolectasias y bronquiectasias por tracción en las bases y quistes pulmonares. Algunas de estas imágenes quísticas están agrupadas, sin poder diferenciar si corresponden a áreas de panalización o a enfisema. Estos cambios descritos no han variado significativamente respecto a examen de febrero de 2019. No se observa focos de condensación ni nódulos de carácter sospechoso. No se observa derrame pleural. Grandes vasos mediastínicos permeables. Placas de ateroma predominantemente no calcificadas parietales en la aorta. Leve dilatación de arteria bronquial. Corazón de tamaño normal, no se observa derrame pericárdico. Linfonodos cervicales inferiores izquierdos de hasta 11 mm, sin cambios. No se observa adenopatías mediastínicas, algunos linfonodos mediastínicos e hiliares derechos calcificados. Sin lesiones óseas de carácter destructivo.
Impresión: Extenso enfisema pulmonar asociado a fibrosis, posiblemente secundarios a hábito tabáquico. Ateromatosis aortocoronaria.